Descripción de hallazgos: Vía aérea central permeable. Estructuras vasculares mediastínicas de trayecto y calibre normal. Escasas placas calcificadas en el arco aórtico. La aorta ascendente no presenta lesiones. No se observa contacto íntimo de la pared posterior del esternón con las estructuras vasculares mediastínicas y cámaras cardíacas. Corazón de tamaño normal. Pericardio fino. Pequeña calcificación en el plano valvular aórtico. Nódulo sólido 6 mm diámetro en el segmento lateral del lóbulo medio (imagen 105). Nódulo solido de 4 mm en el segmento anterior del LSD (imagen 84). Enfisema centrolobulillar y paraseptal leve. Bandas atelectásicas subsegmentarias en ambos lóbulos inferiores. Catéter de quimioterapia con su extremo distal en vena cava superior.
Impresión: Pequeño nódulo pulmonar de naturaleza indeterminada. Enfisema leve. Esclerosis calcificada leve del la válvula aórtica.